INFORME DE TC DE TÓRAX

HALLAZGOS:
Recambio valvular y reemplazo protésico de aorta ascendente. No se observa extravasación del medio de contraste a nivel de la anastomosis. El arco aórtico y aorta descendente no presentan alteraciones. Arbol tráqueo bronquial principal permeable. El tronco de la arteria pulmonar se observa discretamente dilatado (aproximadamente 3.1 cm.). Nódulo calcificado de 3 a 4 mm. de diámetro en el segmento superior del lóbulo inferior derecho. Placas calcificadas en las paredes aórticas. La aorta descendente se observa elongada y provoca fenómenos de atelectasia compresiva en el parénquima pulmonar adyacente del lóbulo inferior izquierdo. No se observa derrame pleural. Asas de alambre en relación a esternotomía media.